TC de tórax
Descripción de hallazgos: Árbol tráqueo-bronquial principal permeable. Grandes vasos mediastínicos de trayecto y calibre normal. Calcificaciones parietales aórticas y de troncos braquicefálico. Parénquima pulmonar con patron de atenuación en vidrio esmerilado con acentuación perihiliar y distribución difusa bilateral asociado a engrosamiento septal bilateral. Escasas condensaciones periféricas en lóbulo medio y língula. Derrame pleural moderado bilateral sin evidencias de loculación. Condensación en ambos lóbulos inferiores asociado al derrame. Linfonodos mediastínicos prominentes con uno de ellos de 11 mm paratraqueal superior derecho. Corazón aumentado de normal, con calcificación de la válvula mitral.
Impresión: Hallazgos de edema pulmonar. Derrame pleural bilateral leve a moderado. Las condensaciones pulmonares pueden ser parte de cuadro congestivo o alguna de ellas corresponder a un compromiso infeccioso. Cardiomegalia. Aterosclerosis aórtica.